Tomografía computada de tórax

Antecedentes:
CA de colon etapa IV. Se cuenta con examen de 27 noviembre de 2015 para comparar.

Descripción de hallazgos:
Los nódulos pulmonares persisten en general sin cambios en el eje mayor, aunque algunos se observan de menor volumen y con pequeñas imágenes aéreas en su espesor. Uno de ellos se ha excavado en el lóbulo inferior izquierdo (imagen 105). Ha disminuido el compromiso intersticial del pulmón derecho, el vidrio esmerilado y las imágenes de ocupación del espacio aéreo peribronquial en el lóbulo inferior. No se han agregado otras alteraciones en el parénquima. No se observa derrame pleural. Corazón y grandes vasos sin cambios. Han disminuido de tamaño las adenopatías mediastínicas p.ej. una adenopatía paratraqueal derecha que medía 12 mm actualmente mide 7 mm y un ganglio subaórtico de 10 mm mide 7 mm. Vía venosa con extremo en tronco braquiocefálico izquierdo. No se observan lesiones óseas destructivas.

Impresión:
Disminución del compromiso intersticial neoplásico del pulmón derecho. Nódulos pulmonares de leve menor tamaño. Disminución de tamaño de adenopatías mediastínicas.